Tomografía computada de tórax

Hallazgos:
Examen técnicamente adecuado, con buena opacificación de la arteria pulmonar y sus ramas. Pequeña efecto de llene de la rama para el segmento medial del lóbulo medio sugerente de trombo. Tronco de la arteria pulmonar de 26 mm de diámetro. Cámaras cardiacas de tamaño conservado, con relación VD/VI < 1. Mínimo derrame pericárdico. Grandes vasos mediastínicos sin alteraciones. Ateromatosis aórtica y vasos supraaórticos. No se observan linfonodos mediastínicos aumentados de tamaño. Árbol traqueo-bronquial principal permeable. Atelectasias basales subsegmentarias bilaterales. Mínimo derrame pleural bilateral, mayor izquierda. No observo focos de condensación, nódulos ni neumotórax. Esqueleto torácico sin lesiones. Espondilosis dorsal.

Impresión:
Imagen sugerente de tromboembolismo pulmonar de la rama del segmento medial del lóbulo medio. Mínimo derrame pleural bilateral. Mínimo derrame pericárdico.